Informe de TC de tórax
Hallazgos: Tráquea y bronquios principales de calibre normal, permeables. Bronquiectasias cilíndricas en segmentos de ambos lóbulos superiores y lóbulo inferior derecho. Discretos tapones mucosos distales asociados. Atelectasia en lóbulo superior derecho subsegmentaria. Leve rellene bronquiolar distal inflamatorio en lóbulo superior izquierdo y lóbulo medio. No se identifican lesiones nodulares sospechosas. Granuloma calcificado de 3 mm en lóbulo superior derecho. No hay evidencias de derrame pleural. Corazón de tamaño normal. Arteria pulmonar de calibre conservado. Aorta de calibre y trayecto normales. Vena cava superior y troncos vasculares supraaórticos permeables. No se identifican adenopatías en el mediastino ni hiliares. No se identifican lesiones óseas. Cambios degenerativos de la columna dorsal.
Impresión: Control Ca gástrico subcardial en etapificación. Examen sin evidencias de compromiso metastásico en tórax por su enfermedad base. Bronquiectasias pulmonares bilaterales con escasos cambios inflamatorios y tapones mucosos asociados.